Descripción de hallazgos: Árbol tráqueo-bronquial principal permeable, con calcificaciones en sus paredes. Cambios cicatriciales en el lóbulo superior derecho asociado a retracción de la pleura, engrosamiento y dilatación bronquial focal a este nivel. Pulmones sin imágenes de condensación. No se observan nódulos sospechosos. No se observa derrame pleural. No se observa linfonodos mediastínicos aumentados de tamaño. Corazón de tamaño normal. Derrame pericárdico de leve cuantía. Calcificaciones en arterias coronarias. Grandes vasos mediastínicos de trayecto y calibre normal. Placas de ateroma con calcificaciones en aorta y troncos arteriales supraaórticos.
Impresión: Cambios cicatriciales en el LSD. Ateromatosis aórtica, de vasos arteriales supraaórticos y coronarios. Leve derrame pericárdico.